Descripción de hallazgos:
Árbol tráqueo-bronquial principal permeable. Grandes vasos mediastínicos de trayecto y calibre normal. Neumotórax izquierdo leve con pequeñas imágenes quísticas aéreas en ápice ipsilateral. No se observan imágenes de condensación ni nódulos. No se observa derrame pleural. No se observa linfonodos mediastínicos aumentados de tamaño. Corazón de tamaño normal. Tiroides levemente aumentada de tamaño de contornos nodulares.

Impresión diagnóstica:
Neumotórax izquierdo leve asociado a pequeños quistes apicales subpleurales. Bocio difuso.